Informe de TC de tórax

Descripción de hallazgos:
Árbol traqueo-bronquial principal permeable. Pulmones adecuadamente insuflados, sin imágenes de condensación ni nódulos sospechosos. Retículo subpleural en áreas declives de ambos lóbulos inferiores, de probable origen hipoventilatorio. Superficies pleurales y pericardio sin alteraciones. Corazón de tamaño normal. Escasa ateromatosis coronaria Grandes vasos mediastínicos de trayecto y calibre normales. Ateromatosis aórtica No se observan linfonodos mediastínicos aumentados de tamaño. Esqueleto torácico sin lesiones de aspecto agresivo. Algunas fracturas costales antiguas a derecha.

Impresión:
Examen sin evidencia de diseminación torácica de primario conocido. Ateromatosis aortocoronaria.